DESCRIPCIÓN DE HALLAZGOS: Árbol tráqueo-bronquial principal permeable. Múltiples nódulos sólidos distribuidos en ambos campos pulmonares. Como ejemplo se identifican: Nódulo de 3 mm en el segmento superior, en el segmento apical del LSD (imagen 37), nódulo de 4 mm en el segmento lateral del lóbulo medio (imagen 87), nódulo de 4 mm en el segmento basal posterior del LID (imagen 120), nódulo de 5 mm en el segmento lateral del LID (imagen 112), nódulo de 4 mm en el segmento anterior del LSI (imagen 66), y nódulo de 5 mm en el segmento posterior del lóbulo del LII (imagen 128). No se observan focos de condensación. Superficies pleurales y pericardio sin alteraciones. Corazón de tamaño normal. Grandes vasos mediastínicos de calibre y trayecto normales. No se observan linfonodos mediastínicos aumentados de tamaño. Nódulo tiroideo izquierdo de 8 mm. Esqueleto torácico sin lesiones traumáticas ni destructivas.
IMPRESIÓN: Nódulos pulmonares bilaterales que pueden corresponden a implantes secundarios. Nódulo tiroideo izquierdo.